Informe de TC de tórax
Descripción de hallazgos: Tráquea y bronquios fuentes permeables. Enfisema paraseptal leve apical bilateral de predominio a derecha. Atelectasias subsegmentarias del segmento basal anteromedial del lóbulo inferior izquierdo. No se observa foco de condensación, derrame pleural ni neumotórax. Corazón de tamaño normal. Sin derrame pericárdico. Ateromatosis calcificada en arterias coronarias. Grandes vasos mediastínicos de trayecto y calibre normales. Pequeña placa calcificada en arco aórtico. No observo linfonodos mediastínicos mayores de 10 mm. Cambios degenerativos de columna vertebral.
Impresión diagnóstica: Enfisema pulmonar. Ateromatosis aortocoronaria.